TC de tórax
Hallazgos: Árbol traqueo-bronquial principal permeable. Múltiples imágenes de densidad metálica centradas en el tejido subcutáneo y plano muscular del dorso izquierdo del tórax (región escapular), compatible con antecedente clínico de perdigones. También sin identifican al menos 9 perdigones de ubicación intrapulmonar y algunos en relación a los elementos posteriores de las vértebras desde T6 hasta T10, con aparente fractura de las apófisis espinosas desde T6 a T8 y de lámina derecha de T7. No se aprecian elementos metálicos en el canal raquídeo. Destaca otro perdigón en pared costal izquierda en íntimo contacto con el bazo, sin identificarse líquido periesplénico a este nivel. En directa relación con perdigones del segmento basal posterior del lóbulo inferior izquierdo, se observa un foco de condensación asociado a vidrio esmerilado, que dado el contexto clínico puede corresponder a un foco de contusión pulmonar. Otro foco de similares características pero de menor tamaño, se identifica en el segmento basal posterior del lóbulo inferior derecho. No se observan nódulos pulmonares sospechosos. No se observa derrame pleural ni pericárdico. Corazón de tamaño normal. Grandes vasos mediastínicos de trayecto y calibre normales. No se observan linfonodos mediastínicos aumentados de tamaño.
Impresión: Imágenes de condensación en segmentos basales posteriores, compatibles con focos de contusión pulmonar. Múltiples imágenes densidad metálica compatible con antecedente clínico de perdigones, asociado a aparentes fracturas de los elementos posteriores desde T6 a T8.